Descripción de hallazgos: Árbol traqueo-bronquial principal permeable. Secreciones traqueales. Algunas opacidades predominantemente peribrocovasculares en las regiones medias y basales de ambos campos pulmonares, con áreas de respeto subpleural asociadas a retículo y opacidades en vidrio esmerilado, similares con respecto estudio previo. Las numerosas bronquiectasias cilíndricas y varicosas y bronquiolectasias por tracción bilaterales de predominio en regiones medias y basales, tampoco muestran cambios significativos. No se ha agregado panalización. Ya no se identifica el foco de condensación en el segmento superior de lóbulo inferior derecho. Tampoco se identifican las pequeñas condensaciones nodulares en campo pulmonar derecho adyacentes a la cisura mayor descritas en estudio de enero de 2018. Enfisema paraseptal y centrolobulillar de predominio en lóbulos medios y superiores, con quistes subpleurales confluentes, con algunos de gran tamaño y que tampoco muestran progresión significativa. Material lineal radiodenso en la língula, que impresiona corresponde a material de sutura. No se aprecia derrame pericárdico ni pleural significativo. Imagen quística subpleural anterior derecha que corresponde a neumotórax loculado residual, sin cambios significativos. Corazón de tamaño conservado. El tronco de la arteria pulmonar mide 28 mm. Adenopatía paratraqueal superior derecha de 10 mm, sin cambios. No se observan otros linfonodos mediastínicos mayores de 10 mm. Fracturas antiguas de los arcos costales anteriores derechos, con puente óseo y algunas calcificaciones adyacentes, sin cambios. Se ha retirado el catéter venoso epicutáneo derecho. Leve dilatación esofágica distal.
Impresión: Enfermedad pulmonar intersticial de predominio peribroncovascular, con elementos de fibrosis, no consistente con UIP y que no ha variado significativamente con respecto a estudio previo. Considerar NSIP- COP. Ya no se identifica al foco de condensación del lóbulo inferior derecho. Enfisema pulmonar. Resto del estudio sin cambios.